TC de tórax
Hallazgos: Árbol tráqueo bronquial principal permeable, con algunas secreciones a nivel de la tráquea superior y bronquio fuente derecho. Engrosamiento bronquial bilateral, Extenso enfisema centrolobulillar y paraseptal bilateral, con algún predominio en lóbulo superior y algunas bulas apicales de hasta 20 mm. Opacidades en vidrio esmerilado bilateral, principalmente en las regiones basales posteriores, mayor a derecha, asociado a pequeñas áreas de ocupación del espacio aéreo en língula y segmento basal antero medial del LII y segmento anterior del LSD. Atelectasias subsegmentarias bibasales. Corazón de tamaño normal. Artefacto metálico en relación a ventrículo izquierdo, que corresponde a clips quirúrgicos. By pass secuencial aorta - circunfleja - descendente posterior y stent en coronaria derecha. Calcificaciones de la válvula aórtica. Grandes vasos mediastínicos de calibre y trayecto conservado. Placas calcificadas de pared aórtica, suturas metálicas de esternorrafia en línea media, continuas. Linfonodos subcarinales y para-traqueales inferiores derechas y para-aórticas levemente aumentados de tamaño, de hasta 13 mm. Suturas metalicas de esternotomía continuas, en línea media. No se observan lesiones óseas destructivas en el esqueleto torácico. Colelitiasis como hallazgo incidental.
Impresión: Opacidades en vidrio esmerilado y focos de ocupación del espacio aéreo sugerentes de etiología inflamatoria infecciosa. Extenso enfisema pulmonar. Colelitiasis.